Informe de TC de tórax
Descripción de hallazgos: Traquea y bronquios permeables, de calibre normal. No se observan focos de condensación. Nódulo de 5 mm basal posterior derecho (imagen 199). Superficies pleurales normales, sin derrame. Aorta torácica y arteria pulmonar de calibre conservado. Aterosclerosis aórtica y coronaria. Corazón levemente aumentado de tamaño. No se observan adenopatías hiliares o mediastínicas. No se identifican lesiones óseas.
Impresión diagnóstica: Nódulo pulmonar derecho inespecífico.